Informe de TC de tórax
Descripción de hallazgos: Árbol traqueo-bronquial principal permeable. Pulmones adecuadamente insuflados, sin imágenes de condensación ni nódulos. Atelectasias subsegmentarias posteriores de los segmentos bibasales. Derrame pleural laminar izquierdo. Corazón de tamaño normal. No se observa derrame pericárido. Grandes vasos mediastínicos de trayecto y calibre normales. No se observan linfonodos mediastínicos aumentados de tamaño. Fractura conminuta de la apófisis cifoides. Fracturas lineales de las apófisis transversas a derecha T7-T8-T9- T10-T11-T12 y segmentos evaluables de L1-L2, sin desplazamiento significativo A nivel del séptimo arco posterior derecho se observa otro rasgo de fractura oblicua, sin desplazamiento significativo.
Impresión diagnóstica: Fractura conminuta de la apófisis cifoides. Fractura del 7mo arco costal posterior derecho. Fracturas de las apófisis transversas derechas de T7 a segmentos evaluables de L2. Derrame pleural laminar izquierdo asociado a atelectasias subsegmentarias bibasales.